Hallazgos:
Tráquea y bronquios principales permeables. En parénquima pulmonar no observo masas, áreas de condensación ni signos de compromiso intersticial. Discretas bulas subpleurales en la región medial del lóbulo superior izquierdo. Nódulo no calcificado de 4 mm segmento apical del lóbulo superior derecho. Nódulo de morfología lineal subpleural a nivel del segmento cisural mayor a izquierda, de 3 mm. No observo adenopatias mediastínicas. Aorta de calibre normal. Corazón de tamaño normal. No hay alteraciones pericárdicas.

Impresión diagnóstica:
Pequeños nódulos pulmonares, de aspecto tomográfico indeterminado.